TC DE TÓRAX
DESCRIPCIÓN DE HALLAZGOS: Vía aérea principal permeable. Condensaciones y focos de vidrio esmerilado bilaterales, algunos de morfología redondeada, que comprometen todos los lóbulos pulmonares, distribución peribroncovascular y periférica, con predominio en los lóbulos inferiores. No se observa derrame pleural ni neumotórax. Grandes vasos mediastínicos de calibre normal. Ateromatosis aórtica. Corazón de tamaño normal. No se observa derrame pericárdico. Ateromatosis coronaria. Adenopatía paratraqueal inferior derecha de 10 mm. No se aprecian lesiones óseas traumáticas ni destructivas. Hígado con disminución difusa de su densidad. Artefactos de movimiento que limitan la evaluación del hemiabdomen superior.
IMPRESIÓN DIAGNÓSTICA: Neumonía multifocal, con patrón altamente sugerente de COVID-19. Adenopatía mediastínica. Ateromatosis aortocoronaria. Esteatosis hepática.